TOMOGRAFÍA COMPUTADA DE TÓRAX
DESCRIPCIÓN DE HALLAZGOS: Adecuado contraste de arteria pulmonar y ramas principales. Defectos de llene que comprometen las ramas arteriales para los segmentos anterior y posterior del lóbulo superior derecho, rama interlobar derecha, língula y segmento basal anteromedial del lóbulo inferior izquierdo compatibles con trombos. El tronco de la arteria pulmonar mide 20 mm. Corazón de tamaño normal, con una relación ventrículo derecho-ventrículo izquierdo menor de uno. Aorta permeable y de calibre normal. Linfonodos mediastínicos de tamaño normal. Vía aérea principal permeable. No se observan imágenes de condensación. Atelectasias subsegmentarias en lóbulos inferiores. No se observa derrame pleural ni neumotórax. Pequeñas calcificaciones en glándula suprarrenal derecha.
IMPRESIÓN: Tromboembolismo pulmonar segmentario bilateral sin signos de sobrecarga ventricular derecha. Calcificaciones en glándula suprarrenal derecha.